TOMOGRAFÍA COMPUTADA DE TÓRAX
HALLAZGOS: Tráquea y bronquios principales permeables. Nódulo pulmonar subsólido, de 4 mm, en segmento basal lateral del LID (no es posible comparar con exámenes previos por existencia de condensaciones en esa zona). Arteria pulmonar de calibre aumentado. Mide 35 mm, sin variaciones significativas respecto estudio previo. Persiste trombo excéntrico en arteria pulmonar izquierda, con repermeabilización de rama del segmento basal lateral del LII. Se observa oclusión por nuevo trombo en rama del segmento anterior del LSI y del lingular , que no se encontraba en examen anterior. Disminución de calibre de las arterias del lóbulo inferior izquierdo. Persiste pequeño defecto de llene lineal en el origen de rama del lóbulo medio. Restantes ramas de arteria pulmonar derecha se observan permeables. Cámaras cardiacas de tamaño normal, con relación VD/VI menor a 1 y sin desviación del septo interventricular. Derrame pericárdico leve a moderado, no visualizado previamente. No se observan linfonodos mediastínicos, hiliares ni parietales aumentados de tamaño. Estructura ósea sin hallazgos significativos.
IMPRESIÓN DIAGNÓSTICA: Tromboembolismo pulmonar crónico, reagudizado en rama del segmento anterior del LSI y lingular, con signos de hipertensión pulmonar. Derrame pericárdico posiblemente en el contexto de hipertensión pulmonar. Nódulo pulmonar de naturaleza indeterminada.